Tomografía computada de tórax
Descripción de hallazgos: Tráquea y bronquios permeables. No se observan focos de condensación ni nódulos. No se observa derrame pleural o neumotórax. Grandes vasos de configuración y calibre normal. Corazón de tamaño normal. No se observan linfonodos hiliares o mediastínicos aumentados de tamaño. No se observan colecciones. Clips quirúrgicos en la región paratraqueal derecha adyacente al cayado de la vena ácigo.
Impresión diagnóstica: Exámenes sin hallazgos patológicos.